Hallazgos: Tráquea y bronquios permeables, de calibre conservado. Leve cambios cicatriciales apicales. No se observan focos de condensación. Opacidades en vidrio esmerilado de distribución peribronquial en ambos lóbulos inferiores y en menor magnitud en el LSI, de contornos mal delimitados, de posible origen inflamatorio. No se observan nódulos sospechosos. No se observa derrame pleural. Grandes vasos del mediastino de trayecto y calibre conservado. Corazón de tamaño normal. Linfonodos hiliares y mediastínicos de tamaño normal. Esófago moderadamente distendida y con líquido en su interior. No se identifican lesiones óseas.
Impresión: Examen sin hallazgos sugerentes de diseminación neoplásica en el tórax. Focos de vidrio esmerilado peribronquial bilateral de aspecto inflamatorio. Moderada distensión con líquido en esófago torácico, posiblemente por retención gástrica.